TC DE TÓRAX
DESCRIPCIÓN DE HALLAZGOS: Árbol traqueo-bronquial principal permeable Masa pulmonar de 30 mm en el segmento superior del lóbulo inferior derecho que ha aumentado de tamaño en comparación a examen previo (20 mm) y además se acompaña de al menos 3 nódulos sólidos adyacentes, el más grande 20 mm, todos en relación al plano de sutura. Otros pequeños nódulos pulmonares sólidos menores de 4 mm, bilaterales. No se observa focos de condensación Superficies pleurales y pericardicas normales. Silueta cardiaca de tamaño normal. Grandes vasos mediastínicos de trayecto y calibre normales. Linfonodos mediastínicos menores a 10 mm de diámetro. Leve espondilosis lumbar, resto del esqueleto torácico sin lesiones destructivas.
IMPRESIÓN: Masa pulmonar y nódulos sólidos en lóbulo inferior, que han aumentado de tamaño respecto a estudio previo.